HALLAZGOS: Árbol traqueo-bronquial principal permeable. No se observa focos de condensación ni nódulos mayores de 4 mm. Superficies pleurales y pericardio sin alteraciones. Corazón aumentado de tamaño, a expensas de cavidades derechas, el VD mide 54 mm. Grandes vasos mediastínicos de trayecto y calibre normales. Imagen lineal densa de 2,2 mm entre el arco aórtico y el tronco pulmonar, en posición ductus arterioso. No se observa adenopatías mediastínicas. Esqueleto torácico sin lesiones traumáticas ni destructivas.
IMPRESIÓN: Examen sin evidencia de diseminación intratorácica. Cardiomegalia a expensas de cámaras derechas y dudoso ductus arterioso permeable. De estimarse clínicamente necesario, puede ser de utilidad complementar estudio con ecocardiograma.